TC de tórax

Hallazgos:
Tráquea y bronquios principales permeables. Enfisema pulmonar de predominio centro lobulillar moderado en ambos pulmones. Granulomas calcificados en ambos campos pulmonares. No se observan focos de condensación ni signos de compromiso intersticial. Grandes vasos de configuración y calibre normal. Ateromatosis aórtica y de arterias coronarias. Corazón de tamaño normal. No se observan linfonodos mediastínicos aumentados de tamaño. Linfonodos hiliares prominentes, especialmente en el lado izquierdo, sin variaciones. Glándulas suprarrenales normales. Quiste hepático en el lóbulo izquierdo, sin variación. Nódulos tiroideos bilaterales, el mayor de ellos de 1.3 cm en el lado izquierdo.

Impresión:
Enfisema pulmonar, Granulomas calcificados. Ateromatosis aórtica y de arterias coronarias. Quiste hepático. Nódulos tiroideos.